HALLAZGOS: Árbol traqueo-bronquial principal permeable. Bronquiectasias cilíndricas y varicosas de los segmentos apical y posterior del LSD y del superior del LID, asociado a patrón en vidrio esmerilado peribronquial, principalmente en el segmento posterior del LSD. Múltiples nódulos centrolobulillares algunos de ellos con patrón en árbol en brote distribuidos de forma bilateral, principalmente en el pulmón derecho, principalmente en LSD y LM del pulmón derecho y algunos en el segmento apicoposterior del LSI y superior del LII. Superficies pleurales y pericardio sin alteraciones. Corazón de tamaño normal. Grandes vasos mediastínicos de trayecto y calibre normales. Ateromatosis aórtica y de vasos supraaórticos, cálcica marginal. Acodamiento de la arteria subclavia derecha, la que se encuentra permeable. Placa ateromatosa calcificada en el origen de la arteria vertebral derecha. Adenopatía paratraqueal inferior derecha de 11 mm. Linfonodo de 7 mm hiliar derecho. Esqueleto torácico sin lesiones traumáticas ni infiltrativas evidentes. Cambios degenerativos de la columna dorsal. Escaso neumomediastino.
IMPRESIÓN: Bronquiectasias cilíndricas y varicosas del LSD y del LID, asociadas a focos de vidrio esmerilado peribronquiales que pueden estar en contexto de focos de hemorragia alveolar vs sobreinfección como principales diagnósticos diferenciales. Correlacionar con cuadro clínico. Nódulos centrolobulillares y en patrón de árbol en brote principalmente de segmentos del LSD Y LSI de posible etiología inflamatoria infecciosa. Escasa cantidad de gas paratraqueal que plantea el diagnóstico diferencial entre pequeños divertículos paratraqueales y escaso neumomediastino. Arteria subclavia derecha elongada, acodada, permeable. Podría estar en contexto de estenosis. Correlacionar con clínica. Adenopatía mediastínica.